Hallazgos: Cambios post quirúrgicos en la región del mediastino posterior en relación al trayecto del esófago, que fue extirpado. Neumomediastino en la región anterior. No se observan colecciones mediastínicas. Corazón aumentado de tamaño, sin cambios al comparar con estudio anterior. Leve derrame pericárdico. En el territorio vascular pulmonar no se observan defectos de llene que sugieren tromboembolismo. El tronco de la arteria pulmonar principal mide 24 mm. La relación del ventrículo derecho-ventrículo izquierdo es menor de uno. Tubo traqueal bien situado. Derrame pleural bilateral leve a moderado asociado a condensación atelectásica en los lóbulos inferiores. Leve enfisema subcutáneo. Derivación cervica con gas en su interior.
Impresión: Sin hallazgos sugerentes de tromboembolismo pulmonar. Cambios post quirúrgicos en el mediastino y leve neumomediastino. Derrame pleural bilateral y atelectasia pasiva de lóbulos inferiores asociado al derrame.